Informe de TC de tórax
Descripción de hallazgos: Árbol tráqueo bronquial principal permeable. Nódulo de 5 mm de diámetro en el segmento lingular inferior . Nódulo de 3.5 mm de diámetro en el vértice del lóbulo superior derecho. Las estructuras vasculares mediastínicas no presentan alteraciones. Cámaras cardíacas de tamaño normal. No se observa derrame pleural. No se observa lesión lítica en el esqueleto visible.
Impresión: Pequeños nódulos pulmonares de naturaleza indeterminada en los segmentos mencionados.